TC de tórax
Descripción de hallazgos: Vía aérea central principal permeable. Persisten las opacidades nodulares de morfología poligonal descritas en el estudio previo, con aspecto de linfonodos intrapulmonares, sin variaciones, la mayor de ellas en segmento basal posterior del LII (imagen 243). No han aparecido nódulos sospechosos ni focos de condensación. Superficie pleural y pericardio sin alteraciones. Grandes vasos mediastínicos de calibre y trayecto conservados. Corazón de tamaño normal. No se observa derrame pericárdico. No identifico adenopatías mediastínicas. Esqueleto torácico sin lesiones óseas traumáticas ni destructivas.
Impresión: Examen sin evidencias de diseminación de primario conocido en el tórax..